TOMOGRAFÍA COMPUTADA DE TÓRAX
HALLAZGOS: El pequeño nódulo de lóbulo medio, con características de linfonodo intrapulmonar, no presenta cambios. No han aparecido otros nódulos pulmonares. Escasas imágenes de impactación mucosa bronquial. Grandes vasos mediastínicos permeables y de calibre normal. Corazón de tamaño normal, pericardio fino. Reservorio de quimioterapia en región pectoral derecha, con extremo de catéter en vena cava superior. No se observa linfonodos mediastínicos aumentados de tamaño. Compromiso óseo difuso, sin cambios
IMPRESIÓN DIAGNÓSTICA: Pequeño nódulo pulmonar con características de linfonodo intrapulmonar, estable. Compromiso óseo difuso sin cambios.